Descripción de hallazgos:
Examen limitado por artefacto de movimiento respiratorio y adquisición en espiración. Árbol traqueo-bronquial principal permeable. Engrosamiento difuso de las paredes bronquiales y algunas secreciones en el lumen de la tráquea y bronquios principales. Atelectasias subsegmentarias en la língula y segmento basal posterior del lóbulo inferior izquierdo. No se observan imágenes de condensación ni nódulos sospechosos. Superficies pleurales lisas. No hay derrame pleural. Corazón de tamaño normal. Calcificaciones en los planos valvulares aórtico y mitral. Grandes vasos mediastínicos de calibre normal. Ateromatosis aortocoronaria y vasos supraaórticos. No se observan linfonodos mediastínicos aumentados de tamaño. Esqueleto torácico sin lesiones infiltrativas evidentes. Secuelas de fracturas costales derechas. Pequeña hernia diafragmática posterior izquierda con contenido adiposo.

Impresión:
Ateromatosis aortocoronaria.